Descripción de hallazgos:
Árbol traqueo-bronquial principal permeable. Focos parcheados de opacidades en vidrio esmerilado bilaterales de predominio posterior y bibasal, algo mayores a derecha, con tenue engrosamiento septal con patrón en empedrado. Pequeños focos de condensación en segmentos posteriores derechos. Superficies pleurales y pericardio sin alteraciones. Corazón de tamaño normal. Grandes vasos mediastínicos de trayecto y calibre normales. Ateromatosis cálcica aórtica y de vasos supraaórticos. No se observan linfonodos mediastínicos aumentados de tamaño. Esqueleto torácico sin lesiones infiltrativas. Fractura flexocompresiva del cuerpo vertebral de L2, con vertebroplastía con cemento. En porciones visibles del abdomen se observa la vesícula con múltiples cálculos calcificados.

Impresión:
Hallazgos tomográficos altamente sugerentes de neumonía por COVID-19. Ateromatosis aórtica y de vasos supraaórticos. Colecistolitiasis.